TOMOGRAFÍA COMPUTADA DE TÓRAX
DESCRIPCIÓN DE HALLAZGOS: Vía aérea principal permeable. No se observa focos de condensación ni nódulos pulmonares mayores de 4 mm. Pequeño nódulo de 2 mm en el segmento basal anteromedial del lóbulo inferior izquierdo (imagen 124), que previamente medía 3 mm, inespecífico. No se observa derrame pleural. Grandes vasos del mediastino permeables y de calibre conservado. Reservorio subcutáneo pectoral derecho con catéter con extremo distal en VD. Corazón de tamaño normal. No se observa derrame pericárdico. Persiste tejido con densidad partes blandas en el mediastino anterior, el de ubicación craneal, por delante de la vena cava superior, ha disminuido de 31 a 28 mm y la lesión caudal que contacta en el pericardio ha disminuido de 38 a 31 mm, medidos en el plano axial. No se observa adenopatías hiliares ni axilares. Esqueleto torácico sin lesiones destructivas.
IMPRESIÓN DIAGNÓSTICA: Disminución de tamaño del tejido de densidad partes blandas del mediastino anterior. Resto sin cambios significativos.